Tomografía computada de tórax

Hallazgos:
Traqueostomía con extremo distal de la cánula a 40 mm de la carina. Mínima dilatación bronquial bibasal. Árbol bronquial principal permeable. Engrosamiento parietal de la tráquea superior, posiblemente por cambios actínicos. Prótesis traqueoesofágica alta, no se observa colecciones periprotésicas ni neumomediastino. Ha desaparecido la opacidad nodular en vidrio esmerilado de segmento posterior del lóbulo superior derecho. Nódulo sólido con calcificación central, benigno, en el lóbulo superior derecho, sin cambios. Opacidades en vidrio esmerilado peribroncovascular en el segmento basal anterior del lóbulo inferior derecho y en la región central del lóbulo medio, en menor cuantía también peribroncovascular en língula inferior y lóbulo inferior izquierdo. No se observan focos de condensación, derrame pleural ni neumotórax. Cisura accesoria en el lóbulo superior izquierdo. Corazón de tamaño normal. No se observa derrame pericárdico. Grandes vasos mediastínicos de trayecto y calibre normal. El tronco de la arteria pulmonar mide 26 mm. Linfonodos mediastínicos de tamaño normal, algunos presentan realce tras la administración de contraste, se mantiene sin cambios linfonodo hiliar derecho de 9 mm. Fractura por aplastamiento del cuerpo vertebral de T5. Espondilosis dorsal. Engrosamiento parietal concéntrico del esófago superior y medio, hasta el nivel de la carina, alcanza 6 mm de espesor y se asocia a aspecto edematoso del tejido adiposo circundante y algunos linfonodos pequeños. Lóbulos tiroideos heterogéneos. Gastrostomía, piel posicionada. Imagen con gas lineal en el lumen vesicular, puede corresponder a un cálculo. Quistes parapiélicos bilaterales.

Impresión:
Examen sin evidencia de diseminación torácica. Opacidad en vidrio esmerilado peribroncovascular bilateral, mayor a derecha, de aspecto inflamatorio Engrosamiento parietal del esófago superior y medio, inespecífico, pudiera ser inflamatorio o actínico.